Tomografía computada de tórax
Hallazgos: Examen técnicamente adecuado, con buena opacificación de la arteria pulmonar y sus ramas. No se observan defectos de llene endovasculares en el árbol arterial pulmonar que sugieran trombos. Tronco de la arteria pulmonar de 24 mm de diámetro. Relación VD/VI < 1. Ambos valores en rango normal. Grandes vasos mediastínicos sin alteraciones. Adenopatías paratraqueales inferiores y subcarinales de hasta 12 mm. Corazón de tamaño normal. Árbol traqueo-bronquial principal permeable. Foco de condensación periférico en el segmento basal anterior del LID con un área central hipodensa. Condensación basal posterior derecha Pequeña condensación en el segmento anterior del LSI. Bandas atelectásicas basales izquierdas. Derrame pleural derecho laminar. Esqueleto torácico sin alteraciones significativas.
Impresión diagnóstica: Sin hallazgos sugerentes de TEP. Condensaciones basales en el lóbulo inferior derecho, una de ellas con área central hipodensa. Pequeña condensación en el LSI. Derrame pleural derecho laminar.